Informe de TC de tórax

Hallazgos:
Examen con artefactos de movimiento, que disminuye la calidad de la imagen Árbol traqueo-bronquial principal permeable. Moderado neumotórax izquierdo, que se distribuye en el ápex y aspecto anterolateral del campo pulmonar y receso costofrénico ipsilaterales en decúbito, sin desviación de las estructuras mediastínicas hacia contralateral. No se observan signos sugerentes de neumo ni hemomediastino. Leve derrame pleural izquierdo, con algunas áreas de densidad heterogénea y aspecto hemático. No se identifica derrame pericárdico. Opacidades nodulares confluyentes en el lóbulo inferior izquierdo, sugerentes de contusión pulmonar Corazón de tamaño normal. Grandes vasos mediastínicos de trayecto y calibre normales. No se identifican adenopatías mediastínicas. Fractura conminuta en el aspecto anterior del cuerpo vertebral de T6, sin desplazamiento significativo, descrito tomografía contemporánea. Resto del esqueleto torácico visualizado sin de las lesiones óseas traumáticas o destructiva

Impresión:
Moderado neumotórax izquierdo, ¡. Leve derrame pleural izquierdo. Signos sugerentes de contusión pulmonar de lóbulo inferior izquierdo. Fractura en el cuerpo vertebral de T6 sin engrosamiento significativo